TC de tórax

Descripción de hallazgos:
Vía aérea principal permeable. Bronquiectasias centrales y varicosas en el lóbulo superior derecho. Cambios postquirúrgicos de segmentectomía superior del LID. Bandas parenquimatosas y líquido pleural residuales derechos, este último de menor cuantía. No se observa nódulos ni derrame pleural a izquierda. No se observan focos de condensación. No se observa nódulos de morfología sospechosa. Tenue patrón de atenuación en mosaico pulmonar bilateral, más acentuado a izquierda. Corazón de tamaño normal. No se observa derrame pericárdico. Calcificaciones coronarias. Grandes vasos mediastínicos de trayecto y calibre conservado. Acentuada disminución de calibre de la arteria pulmonar superior derecha. Colaterales bronquiales derechas desde la aorta descendente hasta 3 mm, desde arterias intercostales derechas inferiores y desde arteria mamaria interna derecha. Placas de ateroma predominantemente hipodensas parietales aórticas. Linfonodos mediastínicos e hiliares de tamaño normal. No se observa lesiones destructivas en el esqueleto torácico. Puentes óseos costales derechos. Bocio con nódulos hipodensos bilaterales que no se han modificado respecto a estudio previo.

Impresión:
Cambios postquirúrgicos en el lóbulo inferior derecho con disminución del derrame pleural. Bocio multinodular. Bronquiectasias centrales derechas. Disminución de calibre de la arteria pulmonar superior derecha, con desarrollo de colaterales sistémico - pulmonares. Ateromatosis aortocoronaria.